HALLAZGOS:
Tráquea y bronquios principales permeables. Engrosamiento bronquial y algunas secreciones en la tráquea. No se observa imágenes de condensación ni nódulos sospechosos. Atelectasia de gran parte de los lóbulos inferiores y parcial de los segmentos posteriores de los lóbulos superiores. Leve vidrio esmerilado en zonas declives, también de aspecto hipoventilatorio. Enfisema centrolobulillar bilateral moderado. Leve derrame pleural bilateral. Superficie del pericardio sin alteraciones. Corazón de tamaño en el lado, principalmente por crecimiento de la aurícula izquierda. Calcificaciones del anillo mitral. Calcificaciones en arterias coronarias. Dilatación de la aorta descendente, con extensas placas de ateroma parcialmente calcificadas, destacando placas hipodensas de superficie ulcerada en el tercio medio de la aorta descendente torácica. Restantes vasos mediastínicos de trayecto y calibre normales. No se observan linfonodos mediastínicos aumentados de tamaño. Acuñamiento del cuerpo vertebral T8. Secuelas de fracturas costales bilaterales. Aumento de tamaño de la glándula tiroides, con nódulos bilaterales.

IMPRESIÓN:
Atelectasias bilaterales. Derrame pleural bilateral leve Enfisema pulmonar moderado. Ateromatosis aortocoronaria, con leve dilatación de aorta descendente. Cardiomegalia. Bocio nodular.